TC DE TÓRAX

DESCRIPCIÓN DE HALLAZGOS:
Aorta torácica de calibre y trayecto conservados en sus segmentos aórticos, no se observa hematomas parietales ni flap de disección. Tronco de la arteria pulmonar de 20 mm de diámetro, sin trombos en sus ramas principales. Corazón de tamaño normal. Linfonodos mediastínicos de tamaño normal. Superficies pleurales y pericardio sin alteraciones. No se observa derrame Árbol traqueo-bronquial principal permeable. Pulmones sin imágenes de condensación ni nódulos sospechosos. Banda atelectásica basal izquierda. Esqueleto torácico sin lesiones de aspecto agresivo. Nódulo tiroideo derecho posterior de 9 mm.

IMPRESIÓN:
Examen sin hallazgos significativos.